Informe de TC de tórax
Hallazgos: Tronco de la arteria pulmonar de 30 mm. Ramas principales e intrapulmonares permeables. No hay evidencia de tromboembolismo. Atelectasia subsegmentaria basal bilateral. Derrame pleural de leve cuantía bilateral. Corazón de tamaño normal, sin dilatación del VD. Aorta torácica de calibre conservado. No hay adenopatía hiliar o mediastínica.
Impresión: Sin evidencia de tromboembolismo pulmonar.